Tomografía computada de tórax

Descripción de hallazgos:
Árbol traqueo bronquial principal permeable. Grandes vasos mediastínicos de trayecto y calibre normal. Ateromatosis cálcica aórtica. Pulmones bien insuflados sin imágenes de condensación ni nódulos. Leve enfisema paraseptal de predominio en los lóbulos superiores. A nivel del ápice derecho observo una masa de base probablemente pleural de 4.4 x 3.5 x 2.1 cm, con densidad grasa y calcificaciones. No se observan linfonodos mediastínicos aumentados de tamaño. Corazón de tamaño normal. Linfonodos mediastínicos aumentados de tamaño. Corazón de tamaño normal.

Impresión:
Masa del ápice derecho de base pleural, de estirpe lipomatosa. Considerar un lipoma o un liposarcoma. Leve enfisema paraseptal.